Informe de TC de tórax

Hallazgos:
Vía aérea principal permeable, con secreciones en bronquios segmentarios y subsegmentarios. Tubo traqueal con extremo distal a 34 mm de la carina. Opacidades en vidrio esmerilado y pequeños focos de condensación bilaterales, de distribución predominante peribroncovascular. Atelectasia completa del lóbulo inferior izquierdo y casi total de los lóbulos superior izquierdo e inferior derecho. Extenso derrame pleural izquierdo espontáneamente hiperdenso. Leve derrame pleural derecho, con densidad de agua. Corazón aumentado de tamaño por dilatación de las aurículas. Ateromatosis coronaria. Calcificación valvular aórtica. No se observa derrame pericárdico. Grandes vasos mediastínicos permeables y de calibre normal. Ateromatosis aórtica. No se observan signos de sangrado activo. Leve dilatación de la vena intercostal superior hasta 13 mm. No se observan linfonodos mayores de 10 mm. No se identifican lesiones óseas de aspecto agresivo. Tubo de drenaje pleural ingresando por el quinto espacio intercostal izquierdo, con extremo distal adyacente al ápice pulmonar. Catéter de hemodiálisis ingresando por vena yugular interna izquierda, con extremo distal en aurícula derecha. Vías centrales central periférica y yugular derechas, con sus extremos distales en vena cava superior y aurícula derecha, respectivamente. Signos de edema de las partes blandas de la pared tóraco-abdominal, sin colecciones. Burbujas de gas y aumento de la densidad de las partes blandas de la región cervical inferior, en relación a sitio de entrada de catéteres; cambios similares en la pared torácica lateral izquierda en relación a sitio de entrada del tubo pleural. Cirrosis hepática con hipertensión portal y cavernomatosis portal. Calcificación vesicular.

Impresión diagnóstica:
Extenso hemotórax izquierdo. Sin evidencias de sangrado activo. Leve derrame pleural derecho. Pequeños focos de condensación y vidrio esmerilado bilaterales. Cardiomegalia leve. Ateromatosis aortocoronaria.